TOMOGRAFÍA COMPUTADA DE TÓRAX
HALLAZGOS: Tráquea y bronquios principales permeables de calibre normal. Parénquima pulmonar de estructura conservada. No se observan focos de consolidación ni nódulos. Superficies pleurales normales. Grandes vasos de configuración normal. La aorta ascendente mide 28 mm y la aorta descendente 22 mm. La arteria pulmonar principal mide 24 mm. Corazón de tamaño normal. Linfonodos mediastínicos sin alteración.
IMPRESIÓN DIAGNÓSTICA: Examen sin hallazgos significativos.